Descripción de hallazgos:
Se logra adecuado contraste a nivel de arteria pulmonar y ramas segmentarias. No se observan defectos de llene sugerentes de trombos. Arteria pulmonar a nivel de la bifurcación de calibre normal. Cámaras cardiacas de tamaño normal, sin desviación de septo y con relación VD/VI menor a 1. Grandes vasos mediastínicos de trayecto y calibre normal. Árbol tráqueo-bronquial principal permeable. Pulmones sin imágenes de condensación ni nódulos sospechosos. Opacidades en vidrio esmerilado aisladas periféricas en LM y língula. Opacidades en vidrio esmerilado periféricas bibasales, posiblemente hipoventilatorias. Engrosamiento regular del intersticio interlobulilllar, simétrico y bilateral de predominio en ambas bases. Superficies pleural y pericárdica sin alteraciones. No se observa linfonodos mediastínicos aumentados de tamaño.

Impresión:
Examen sin evidencia de tromboembolismo pulmonar. Engrosamiento del intersticio periférico bibasal-simétrico y opacidades en vidrio esmerilado aisladas, lo que puede estar en contexto de edema intersticial no hidrostático.